Hallazgos:
Árbol traqueo-bronquial principal permeable. Pulmones adecuadamente insuflados sin nódulos. Algunas opacidades alveolares subpleurales bilaterales de predominio a derecha. Superficies pleurales y pericardio sin alteraciones. Corazón de tamaño normal. Grandes vasos mediastínicos de calibre normales. Como variante anatómica se identifica subclavia derecha aberrante, que nace desde el arco aórtico. Leve ateromatosis aortica calcificada. No se observan linfonodos mediastínicos aumentados de tamaño. Tiroides levemente aumentada de tamaño. Esqueleto torácico sin lesiones traumáticas ni infiltrativas evidentes.

Impresión:
Examen sin hallazgos sugerentes de diseminación en el tórax Leves cambios fibrosos apicales.